INFORME DE TC DE TÓRAX

DESCRIPCIÓN DE HALLAZGOS:
Árbol traqueo-bronquial principal permeable. Bandas atelectásicas bibasales, en lóbulo medio y língula. Nódulo sólido de 4 mm en el segmento superior del LII (imagen 48). Nódulo sólido de 3 mm en el lóbulo inferior derecho (imagen 91). Superficies pleurales y pericardio sin alteraciones. No se observa derrame plerual. Corazón de tamaño normal. Grandes vasos mediastínicos de trayecto y calibre normales. Algunas placas de ateroma calcificada en el aspecto inferior del arco aórtico. No se observan linfonodos mediastínicos aumentados de tamaño. Esqueleto torácico sin lesiones traumáticas ni infiltrativas evidentes. Pequeña hernia hiatal por deslizamiento.

IMPRESIÓN:
Hernia hiatal por deslizamiento. Pequeños nódulos pulmonares de naturaleza indeterminada.